Tomografía computada de tórax
Descripción de hallazgos: Árbol tráqueo-bronquial principal permeable. Grandes vasos mediastínicos de trayecto y calibre normal. Pulmones bien insuflados, sin imágenes de condensación, en el segmento superior del lóbulo inferior se observa un nódulo de 4,5 mm de aspecto inespecífico. No se observa derrame pleural. No se observa linfonodos mediastínicos aumentados de tamaño. Rasgo de fractura oblicuo del tercio medio del cuerpo esternal. Corazón de tamaño normal. No se observa derrame pericárdico.
Impresión diagnóstica: Fractura de esternón no desplazada. Resto del examen sin hallazgos de significado patológico.